Informe de TC de tórax

Hallazgos:
Árbol traqueo-bronquial principal permeable. Leve engrosamiento de la pared bronquial, de predominio en ambos lóbulos inferiores. Persisten algunas imágenes de impactación mucosa en el lóbulo medio. Han aparecido pequeñas opacidades peribronquiolares en vidrio esmerilado en los lóbulos inferiores. No han aparecido nódulos sospechosos. No se identifica imágenes de condensación. Trazas de enfisema centrolobulillar. Superficies pleurales y pericardio sin alteraciones. Corazón de tamaño normal. Grandes vasos mediastínicos de trayecto y calibre normales. Reservorio de quimioterapia en la región pectoral derecha, con extremo distal del catéter en vena cava superior, sin cambios. No se observa linfonodos mediastínicos aumentados de tamaño. Esqueleto torácico sin lesiones infiltrativas evidentes.

Impresión:
Examen sin evidencia de diseminación torácica. Pequeñas opacidades en vidrio esmerilado en lóbulos inferiores, posiblemente inflamatorias.